Descripción de hallazgos:
Vía aérea central permeable. Se observa varios traquioceles. Múltiples bronquiectasias quísticas y cilindricas en ambos campos pulmonares, de distribución difusa con algun predominio en lóbulo medio y língula, abundante impactación mucosa completa y parcial en bronquiectasias, lo que en segmento superior del LID genera niveles hidroaereos. Se observa múltiples imágenes de árbol en brote hacia la periferia de los lóbulos medio, língula y ambos lóbulos inferiores, en segmentos con bronquiectasias. No observo imágenes de condensación. Superficies pleurales lisas, sin derrame. Grandes vasos mediastínicos de trayecto conservado. La aorta ascendente mide 34 mm y la descendente mide 25 mm. El tronco de la arteria pulmonar mide 27 mm. Se observa múltiples linfonodos mediastínicos, no mayores de 10 mm. Corazon de tamaño conservado. Pericardio sin alteraciones.

Impresión diagnóstica:
Múltiples bronquiectasias difusas en ambos campos pulmonares, con extensos fenómenos de impactación mucosa y algunos niveles hidroaereos.